Hallazgos: Artefactos de movimiento respiratorio que limitan la interpretación de examen. Examen técnicamente adecuado, con buena opacificación de la arteria pulmonar y sus ramas. No se observa defectos de llene en el árbol arterial pulmonar compatibles con trombos. Tronco de la arteria pulmonar de 26 mm de diámetro. Corazón aumentado de tamaño, con relación VD/VI < 1. Calcificaciones en arterias coronarias Aorta elongada con calcificaciones parietales. restantes vasos mediastínicos de calibre y trayecto habituales. No se observa linfonodos mediastínicos aumentados de tamaño. Pericardio sin alteraciones. Derrame pleural laminar bilateral asociado a atelectasias pasivas. Árbol traqueo-bronquial principal permeable. Pulmones poco insuflados, sin imágenes de condensación ni nódulos sospechosos mayores de 6 mm. Acuñamiento anterior de las 7°, 11° y 12° vertebras dorsales. Fracturas costales antiguas bilaterales. Prótesis metálica humeral izquierda. Hernia hiatal por deslizamiento
Impresión: Examen sin evidencias de tromboembolismo pulmonar. Derrame pleural laminar bilateral. Cardiomegalia. Ateromatosis aorto-coronario. Fracturas por aplastamiento de la 7°, 11° y 12° vertebras dorsales. Fracturas costales antiguas.